TC DE TÓRAX

Antecedentes clínicos de nódulos pulmonares en control. Se dispone de tomografía computada previa del 20 de noviembre del 2018 para comparar. Hallazgos. Tráquea y bronquios de calibre normal, permeables. Mayor atenuación pulmonar determinado por fenómenos de hipoinsuflación pulmonar. Múltiples nódulos pulmonares sólidos bilaterales de hasta 5 mm en los distintos segmentos pulmonares bilaterales, que no han variado significativamente de tamaño respecto del control previo. No se han agregado nuevas lesiones nodulares pulmonares. No se observa derrame pleural. Corazón de tamaño normal. Ateromatosis aortocoronaria, sin cambios. Arteria pulmonar de calibre conservado. No se han agregado adenopatías en mediastino. Pequeña hernia hiatal. No se identifican lesiones óseas.

IMPRESIÓN:
Múltiples nódulos pulmonares bilaterales estables. Examen sin variación respecto del control previo.